Informe de TC de tórax
Descripción de hallazgos: Tráquea y bronquios principales permeables. Estructuras vasculares mediastínicas de trayecto y calibre normales. No se observa linfonodos mediastínicos aumentados de tamaño. No se observan nódulos pulmonares sospechosos. Escasas imágenes de impactación mucosa de bronquios subsegmentarios. Corazón de tamaño normal. Pericardio fino.
Impresión: Sin evidencia de diseminación intratorácica de su enfermedad de base